Informe de TC de tórax
Hallazgos: Traquea y bronquios permeables, de calibre conservado. Moderado derrame pleural derecho, con signos de tabicación, engrosamiento pleural y aumento de densidad del tejido adiposo extrapleural, sugerente de cambios inflamatorios a este nivel. Condensación y atelectasia en el lóbulo inferior derecho. No se observan lesiones cavitadas ni signos de necrosis pulmonar. Leve derrame pleural izquierdo. Grandes vasos de este trayecto conservado. Aumento de calibre del trono de la arteria pulmonar, mide 34 mm. Ateroesclerosis aórtica y de arterias coronarias. Corazón aumentado de tamaño. Pericardio sin alteraciones. Linfonodos subcarinales e hiliares levemente aumentados de tamaño. En la estructura ósea se observa una lesión mixta lítica - esclerótica en 9º cuerpo vertebral con compromiso de los elementos posteriores, que estaba presente en exámenes previos, así como también irregularidad en la superficie ósea en el cuerpo vertebral de T6. Pequeño nódulo tiroideo derecho de 8 mm sin cambios al comparar con examen previo del año 2013.
Impresión: Moderado derrame pleural derecho, tabicado. Condensación y atelectasia en el lóbulo inferior derecho. Leve derrame pleural izquierdo. Cardiomegalia. Aumento de calibre del tronco de la arteria pulmonar. Ateroesclerosis aórtica y coronaria.